Tomografía computada de tórax
Descripción de hallazgos: Árbol traqueo bronquial principal permeable. No se observa focos de condensación. Nódulo en segmento basal posterior derecho de 2.5 mm y en segmento basal lateral del LID de 4 mm. Nódulo de 3 mm en el segmento apicoposterior izquierdo. Superficies pleural y pericárdico sin alteraciones. No se evidencia derrame pleural. Corazón de tamaño normal. Grandes vasos mediastínicos de trayecto y calibre normal. No se observa linfonodos mediastínicos aumentados de tamaño. En segmento IV A se observa lesión hipodensa que mide 38 mm. Numerosas lesiones óseas líticas compatibles con implantes secundarios.
Impresión: Metástasis óseas. Lesión focal hepática, en lóbulo izquierdo. Pequeños nódulos pulmonares de naturaleza indeterminada.